TOMOGRAFÍA COMPUTADA DE TÓRAX

HALLAZGOS:
Tráquea y vía aérea central permeable. Pulmones bien insuflados, con leve enfisema. Opacidad alargada subpleural de 4 mm. a izquierda, sin cambios. No observo nódulos pulmonares sospechosos. No hay derrame pleural ni pericárdico. Corazón de tamaño normal con hipertrofia del ventrículo izquierdo y calcificaciones acentuadas en la válvula aórtica. Aorta con calcificaciones en el cayado, arteria pulmonar de calibre normal. Leve dilatación del esófago torácico. No observo lesiones óseas sospechosas.

IMPRESIÓN:
Sin evidencias de diseminación al tórax. Signos de valvulopatía aórtica (estenosis).